Informe de TC de tórax

Hallazgos:
Examen técnicamente adecuado, con buena opacificación de la arteria pulmonar y sus ramas. No se observa defectos de llene centrales compatibles con trombos. Tronco de la arteria pulmonar mide 29 mm. Cámaras cardíacas de tamaño aumentado, a expensas de crecimiento de ambas aurículas, con relación VD/VI menor a 1. Prótesis valvular mitral y aórtica. Grandes vasos mediastínicos de trayecto y calibre normales. Superficies pleurales y pericardio sin alteraciones. No se observa linfonodos mediastínicos aumentados de tamaño Árbol traqueo-bronquial principal permeable. Patrón de atenuación en mosaico bilateral, con algunas opacidades nodulares centrolobulillares hacia los lóbulos inferiores. Alambres de esternotomía continuos. Esqueleto torácico sin lesiones traumáticas ni destructivas.

Impresión:
Examen sin evidencia de tromboembolismo pulmonar. Cardiomegalia, con crecimiento biauricular. Patrón de atenuación en mosaico bilateral, lo que puede reflejar cambios obliterativos los de la vía aérea.